Informe de TC de tórax
Descripción de hallazgos: Árbol traqueobronquial principal permeable. No se observan focos de condensación ni nódulos pulmonares de aspecto sospechoso. Leve neumotórax bilateral, mayor a derecha, de similar cuantía con respecto al estudio previo. No se identifica derrame pleural ni pericárdico. Corazón de tamaño normal. Grandes vasos mediastínicos de trayecto calibre conservado. Extenso neumomediastino y enfisema de partes blandas de la pared torácica, que se extiende a las regiones supraclaviculares, cuello y cara y a abdomen. No se identifica extravasación del medio de contraste oral, que sugiera perforación esofágica. No se identifican linfonodos mayores de 10 mm ni colecciones líquidas en el mediastino. No se observan lesiones óseas de aspecto agresivo.
Impresión diagnóstica: Estudio sin evidencia de perforación esofágica. Leve neumotórax bilateral sin cambios. Extenso neumomediastino y enfisema de partes blandas, sin variación respecto a estudio previo.